Hallazgos:
En el territorio vascular pulmonar no se observan defectos de llene que sugieran trombo embolismo. El tronco de la arteria pulmonar mide 24 mm. La relación VD - VI es menor de 1. Corazón de tamaño normal. Linfonodos mediastínicos de tamaño normal. La aorta ascendente mide 28 mm y la aorta descendente 20 mm. Tráquea y bronquios permeables y de calibre conservado. Leve derrame a moderado derrame pleural bilateral mayor a izquierda. Tubo de drenaje pleural en la base del hemitórax izquierdo con extremo en el seno costofrénico posterior. Condensación en el segmento superior, posterior y lateral del lóbulo inferior izquierdo. Escasas opacidades atelectásicas basales derechas, asociada al derrame. Leve enfisema subcutáneo izquierdo. Leve enfisema mediastínico antero inferior.

Impresión:
Sin evidencias de tromboembolismo pulmonar. Derrame pleural bilateral mayor en el lado izquierdo. Condensación en el lóbulo inferior izquierdo. No es posible definir si corresponde sólo a atelectasia o neumonia. Opacidades atelectásicas subpleurales basales derechas. Leve enfisema subcutáneo izquierdo.